Informe de TC de tórax

Descripción de hallazgos:
Árbol traqueo-bronquial principal permeable. Pulmones adecuadamente insuflados, sin imágenes de condensación. Imagen nodular de 20 mm a nivel del segmento superior del LID, junto con otros tres nódulos de menor tamaño localizados en el mismo segmento, el más grande de 8 mm. Se asocian a densidades lineales, bronquiectasias cicatriciales adyacentes y retracción pleural. Los nódulos menores tienen calcificaciones puntiformes y el nódulo de mayor tamaño alcanza densidad de hasta 120 UH lo que sugiere corresponden a lesiones secuelares de la TBC previa. No se observa árbol en brote. No se observa derrame pleural. Superficies pleurales y pericardio sin alteraciones. Corazón de tamaño normal. No se observa derrame pericárdico. Grandes vasos mediastínicos sin alteraciones. No se observan linfonodos mediastínicos aumentados de tamaño. Esqueleto torácico sin lesiones.

Impresión:
Nódulos pulmonares derechos con aspecto de secuelas de TBC. No se observan signos de actividad en el presente control.